TOMOGRAFÍA COMPUTADA DE TÓRAX

HALLAZGOS:
Calcificaciones de la pared aórtica en el arco y en el segmento descendente. No se identifican calcificaciones en el segmento tubular ascendente. Calcificaciones en arterias coronarias, incluyendo sus respectivas emergencias desde los senos valvulares aórticos, y en los vasos supraaórticos. Grandes vasos mediastínicos de trayecto y calibre normales. Corazón de tamaño normal. Árbol tráqueo-bronquial principal permeable. Pulmones sin imágenes de condensación. Atelectasias subsegmentarias en ambos lóbulos inferiores. No se observa derrame pleural. No se observa linfonodos mediastínicos aumentados de tamaño.

IMPRESIÓN:
Ateromatosis cálcica aórtico coronaria y de vasos arteriales supraaórticos.